Hallazgos: En el territorio vascular pulmonar, no se observan defectos del llene, que sugieran tromboembolismo. El tronco de la arteria pulmonar es de calibre normal, mide 25 mm. Corazón de tamaño normal. Engrosamiento y calcificación en la válvula aórtica. La relación ventrículo derecho - ventrículo izquierdo es menor de 1. Aorta ascendente aumentada de calibre. La región sinusal mide 40 mm y la porcion tubular 43 mm. Engrosamiento de la pared de la aorta y de la arteria subclavia izquierda de aspecto arteroesclerótico. No se observa signos de disección o hematoma de la pared. Linfonodos hiliares y mediastínicos sin alteraciones. Tráquea y bronquios permeables, de calibre conservado. Engrosamiento bronquial bilateral. No se observan focos de condensación. Banda atelectásica en la língula. Pequeños nódulos pulmonares bilaterales, el mayor de ellos de 6 mm ubicado en el segmento lingular inferior.
Impresión: Examen sin evidencias de tromboembolismo pulmonar. Dilatación de aorta ascendente. Valvulopatía aórtica. Signos inflamatorios bronquiales. Pequeños nódulos pulmonares bilaterales, de naturaleza indeterminada.